Hallazgos:
Árbol traqueobronquial principal permeable. Grandes vasos mediastínicos de trayecto y calibre normal. Pulmones bien insuflados, sin imágenes de condensación ni nódulos. No se observa derrame pleural. Linfonodos paratraqueales bilaterales, paraaorticos, subcarinales y paracardiacos aumentados de tamaño. También se observan linfonodos en ligamento gastrohepático aumentados de tamaño. Corazón de tamaño normal. Hepatoesplenomegalia.

Impresión:
Adenopatías mediastínicas y del ligamento gastrohepático que, en un paciente inmunosuprimido, podrían estar en el contexto de un síndrome linfoproliferativo o infeccioso. Hepatoesplenomegalia.